TC de tórax

Descripción de hallazgos:
Adecuado contraste de la arteria pulmonar y sus ramas. No se identifica trombos de tipo agudo ni crónico en la circulación arterial pulmonar. Tronco arteria pulmonar de calibre normal, mide 24 mm. Corazón aumentado de tamaño, por crecimiento de las cámaras izquierdas, el VI mide aproximadamente 57 mm. No se observa derrame pericárdico. Aorta torácica de calibre normal, permeable, con placas de ateroma en el arco. No se identifica adenopatías mediastínicas. Linfonodo hiliar derecho de 9 mm. Vía aérea principal permeable, con leve engrosamiento de las paredes bronquiales en los lóbulos inferiores. No se observa focos de condensación. Derrame pleural derecho laminar. Atelectasias subsegmentarias basales derechas. No se identifica nódulos pulmonares sospechosos. Esqueleto torácico sin lesiones destructivas ni traumáticas.

Impresión:
Sin evidencias de tromboembolismo pulmonar. Derrame pleural laminar derecho. Pequeña adenopatía hiliar derecha, inespecífica. Dilatación ventricular izquierda.